Hallazgos:
En el territorio vascular pulmonar no se observan defectos de llene que sugieran tromboembolismo. El tronco de la arteria pulmonar es de calibre normal, mide 26 mm. Corazón con prominencia de cavidades izquierdas. Calcificaciones en el anillo la válvula mitral. La aorta ascendente mide 42 mm y la descendente 29 mm. Placas de ateroma en el cayado y aorta descendente. Linfonodos mediastínicos levemente aumentados de tamaño. Persiste el extenso compromiso parenquimatoso en vidrio esmerilado y de relleno alveolar bilateral, similar al estudio anterior. El diagnóstico diferencial es amplio y comprende un compromiso infeccioso, distress respiratorio, neumonia organizada y eventualmente una reacción medicamentosa. Cambios fibrosos descritos previamente sin cambios. No se observan hallazgos de edema pulmonar. No se observa derrame pleural.

Impresión:
Examen sin hallazgos sugerentes de tromboembolismo pulmonar.